Informe de TC de tórax

Descripción de hallazgos:
Vía área principal permeable. Pulmones sin imágenes de condensación o nódulos sospechosos. Pequeño nódulo subpleural poligonal en el segmento basal anterior del lóbulo inferior derecho (imagen 116), de aspecto no agresivo y sin cambios. Superficies pleurales y pericardio sin alteraciones. Corazón de tamaño normal. Grandes vasos mediastínicos de calibre y trayecto normales. No se observan linfonodos mediastínicos mayores a 10 mm. Esqueleto toracico sin lesiones destructivas.

Impresión:
Examen sin hallazgos sugerentes de lesiones neoplásicas secundarias endotorácicas.